Informe de TC de tórax
Antecedentes clínicos: CA de colon.
Hallazgos: Los nódulos pulmonares bilaterales permanecen estables, uno de ellos ubicado en el lóbulo inferior derecho (imagen 88) presenta un leve mayor tamaño, medía 6 mm y mide 7,6 mm sin embargo en este control se observa claramente excavado. No han aparecido otros nódulos. Superficies pleurales normales. Corazón y grandes vasos sin cambios. No se observan adenopatías mediastínicas o hiliares. Estructura ósea sin lesiones.